Informe de TC de tórax
Hallazgos: Adecuado contraste de arteria pulmonar y ramas principales. No se observa defectos de llene sugerentes de trombos. La rama para el segmento basal lateral del lóbulo inferior derecho es pequeña. El tronco de la arteria pulmonar es de calibre normal, mide 29 mm. Cámaras cardíacas con aumento de diámetro del ventrículo derecho, con una relación VD - VI mayor de 1. Aorta torácica de calibre normal, permeable, con placas de ateroma hipodensas en el arco, que se extienden al origen de la arteria común izquierda. Linfonodos mediastínicos de tamaño normal. Vía aérea principal permeable. No se observa focos de condensación ni derrame pleural. Nódulo sólido periférico de 6 mm en segmento basal lateral del lóbulo inferior derecho. Esqueleto torácico sin lesiones destructivas. Aumento difuso de tamaño de la glándula tiroides.
Impresión: Examen sin evidencias de tromboembolía pulmonar. Leve dilatación del ventrículo derecho. Nódulo pulmonar derecho de naturaleza indeterminada. Ateromatosis aórtica y de troncos supraaórticos. Bocio difuso.